INFORME DE TC DE TÓRAX
DESCRIPCIÓN DE HALLAZGOS: Árbol tráqueo bronquial principal permeable. Cambios postquirúrgicos en el LSD. Engrosamiento bronquial difuso de los bronquios de LSD y LM. Se ha hecho más evidente pequeño nódulo sólido de 3 mm en el segmento posterior del LII (imagen 90), que no ha variado de tamaño. Resto de los nódulos pulmonares descritos en exámenes previos, sin cambios. Ha reaparecido derrame pleural laminar bilateral, algo mayor a izquierda. Leve derrame pericárdico, similar a estudio del 07.05.2015. Se ha retirado el reservorio de quimioterapia en región subpectoral derecha, observando aumento de atenuación del celular subcutáneo con una pequeña burbuja aérea en el antiguo sitio de inserción. Línea venosa yugular derecha con extremo distal en aurícula derecha. Linfonodos axilares, sin cambios con respecto a examen previo. No se identifican linfonodos mayores de 10 mm en el mediastino. No se identifica lesiones óseas destructivas o infiltrativas en esqueleto torácico.
IMPRESIÓN DIAGNÓSTICA: Pequeños nódulos pulmonares izquierdos, sin cambios relevantes con respecto a examen previo. Derrame pleural laminar bilateral. Derrame pericárdico sin cambios.